Hallazgos:
Árbol traqueo-bronquial principal permeable. Pequeño divertículo traqueal en el aspecto posterolateral derecho de 3 mm. No se observa focos de condensación. Nódulos de 3 mm en segmento anterior de lóbulo superior derecho (imágenes 87 y 110). No se observa nódulos menores de 4 mm. Superficies pleurales y pericardio sin alteraciones. Corazón de tamaño normal. Ateromatosis cálcica de arterias coronarias. Grandes vasos mediastínicos de trayecto y calibre normales. Calcificaciones parietales aórticas. Linfonodos paracardíacos derechos de 7 mm. Esqueleto torácico sin lesiones traumáticas ni destructivas. Signos de daño hepático crónico, asociado a esplenomegalia y varices perigástricas..

Impresión:
Pequeños nódulos pulmonares derechos de naturaleza indeterminada. Ateromatosis cálcica aortocoronaria. Pequeñas adenopatías paracardíacas derechas.